Informe de TC de tórax
Descripción de hallazgos: Traquea y bronquios principales permeables, de calibre conservado. Densidades lineales biapicales, de aspecto cicatricial. Nódulo calcificado de 3 mm segmento apical del lóbulo superior derecho, sin cambios respecto del examen previo. Engrosamiento pleural póstero-inferior del hemitórax derecho de 18 mm de ancho y 6 mm de espesor, calcificado. No se observan focos de condensación ni otros nódulos pulmonares. Grandes vasos mediastínicos de calibre conservado. La arteria pulmonar mide 23 mm, la aorta ascendente 28 mm y la aorta descendente 22 mm. No se observan linfonodos mediastínicos, hiliares ni parietales aumentados de tamaño. Corazón de tamaño normal. Pericardio sin alteraciones. Estructura ósea sin hallazgos patológicos.
Impresión: Nódulo pulmonar calcificado, sin cambios. Densidades lineales biapicales de aspecto cicatrizal Engrosamiento pleural focal calcificado residual.